TC de tórax
Hallazgos: Vía aérea principal permeable. No se observan focos de condensación. Nódulo de 4 mm en segmento basal lateral del lóbulo inferior derecho. Nódulo de 5 mm en segmento superior del lóbulo inferior izquierdo. No se observa derrame pleural. Grandes vasos mediastínicos de calibre conservado. Corazón de tamaño normal. Linfonodos mediastínicos de tamaño normal.
Impresión: Pequeños nódulos pulmonares bilaterales de naturaleza indeterminada.